TC de tórax

Hallazgos:
Tráquea y bronquios principales permeables y de calibre conservado. No se observan nódulos pulmonares ni focos de condensación. Superficies pleurales normales. Grandes vasos de configuración y calibre conservado. Corazón de tamaño normal. No se observan linfonodos hiliares o mediastínicos aumentados de tamaño. No se observan adenopatías en las regiones cervicales inferiores.

Impresión:
Examen sin hallazgos sugerentes de diseminación secundaria.